Descripción de hallazgos:
Aorta torácica tortuosa, con múltiples placas ateromatosas, algunas calcificadas. La aorta ascendente se encuentra levemente dilatada, mide 39mm de diámetro. El arco aórtico mide hasta 32mm de diámetro transverso y presenta una lesión sacular, que impresiona atravesar la media y que tiene una profundidad de 7mm, compatible con una úlcera penetrante. No hay evidencias flap de disección ni imágenes categóricas de hematomas intramurales. La aorta descendente presenta un aneurisma sacular a nivel del tercio proximal, que mide hasta 10mm de profundidad. Hacia distal presenta dos dilataciones aneursmáticas fusiformes de 34 y 37mm de diámetro. Arteria subclavia izquierda con oclusión completa a nivel de su origen en el arco aórtico. Tronco arterial braquiocefálico permeable con un aneurismas acular a nivel de su origen, de 15mm. Carótidas comunes en sus porciones visibles, de calibre y trayecto normales, permeables. Tronco de la arteria pulmonar de 21mm de diámetro. Corazón aumentado de tamaño, con dilatación de aurícula derecha. No se observan hematomas mediastínicos. Linfonodos mediastínicos de tamaño normal. No hay evidencia de derrame pleural ni pericárdico. Árbol traqueo-bronquial principal permeable. Atelectasias bibasales, mayor en base izquierda y en relación a dilatación aneurismática de aorta descendente. No se observan imágenes de condensación ni nódulos de aspecto sospechoso.

Impresión:
Marcada ateromatosis aórtica, con imagen compatible con ulcera penetrante de arco aórtico. Aneurisma sacular de aorta descendente. Dilataciones aneurismáticas fusiformes de aorta descendente. Leve dilatación de aorta ascendente. Oclusión completa de arteria subclavia izquierda a nivel de su origen. Aneurisma sacular en origen de tronco arterial braquiocefálico. Dilatación de aurícula derecha.